TC DE TÓRAX

DESCRIPCIÓN DE HALLAZGOS:
Árbol tráqueo bronquial principal permeable. Persiste el patrón micronodular difuso de distribución al azar, sin cambios significativos, con retículo intralobulillar y vidrio esmerilado periféricos bilaterales, asociado a algunas bronquiolectasias por tracción. No se observa panal. En relación a los nódulos del lóbulo inferior izquierdo, el de mayor tamaño mide 18 mm, sin cambios. Los tres nódulos satélites adyacentes (imágenes 217, 231 y 234) han aumentado de tamaño, actualmente miden 12, 8 y 11 mm respectivamente (antes midieron 9, 6 y 8 mm respectivamente). Se ha hecho evidente otro nódulo satélite de 5 mm en el LII (imagen 256). Sin derrame pleural ni pericárdico. Corazón de tamaño normal. Ateromatosis parcialmente calcificada aorto-coronaria y de ramas supraaórticas. Grandes vasos mediastínicos de calibre conservado. No se identifica linfonodos mediastínicos aumentados de tamaño. Hernia hiatal por deslizamiento sin cambios. Múltiples lesiones osteolíticas y osteoblásticas del esquelético torácico, sin cambios significativos. Nódulo tiroideo izquierdo hipodenso de 5 mm.

IMPRESIÓN DIAGNÓSTICA:
Nódulo pulmonar en lóbulo inferior izquierdo, sin cambios respecto a estudio previo. Han aumentado de tamaño los nódulos satélites a la lesión principal. Patrón micronodular bilateral y enfermedad pulmonar difusa con fibrosis, sin variaciones significativas. Metástasis óseas sin cambios relevantes. Hernia hiatal, ateromatosis aortocoronaria y de ramas supraaórticas y un pequeño nódulo tiroideo izquierdo sin cambios.